TOMOGRAFÍA COMPUTADA DE TÓRAX
DESCRIPCIÓN DE HALLAZGOS: Tráquea y bronquios principales permeables. No se observa foco de condensación pulmonar. No se identifican nódulos pulmonares sospechosos. Las pequeñas imágenes nodulares visibles miden 3 mm o menos y no presentan variaciones. Algunas opacidades irregulares lineales subpleurales en zonas dependientes, probablemente hipoventilatorias. Superficie pleural y pericárdica sin alteraciones. Grandes vasos mediastínicos de calibre y trayecto normal. Corazón de tamaño normal. No se observan linfonodos mediastínicos aumentados de tamaño. No se observa lesiones óseas infiltrativas ni traumáticas evidentes. Leve aumento de volumen tiroideo Cambios degenerativos en columna dorsal, sin cambios significativos con respecto a estudio previo.
IMPRESIÓN DIAGNÓSTICA: Examen sin cambios al comparar con estudio anterior.